TC de tórax
Hallazgos: Árbol tráqueo bronquial principal permeable. No se observan condensaciones, derrame pleural ni neumotórax. Nódulos pulmonares de 2 mm paracisural derecho, de 3 mm en el segmento superior del lóbulo inferior izquierdo y de 5 mm en el segmento anterior del lóbulo superior izquierdo. Pleura y pericardio sin alteraciones. No se observa linfonodos mediastínicos aumentados de tamaño. Pequeño linfonodo paracardiaco derecho de 4 mm. Vasos mediastínicos de calibre normal, la aorta ascendente mide 31 mm y el tronco de la arteria pulmonar 30 mm. Corazón de tamaño normal. Reservorio de quimioterapia anterior al músculo pectoral mayor derecho, con catéter con su extremo en vena cava superior.
Impresión: Nódulos pulmonares bilaterales, de naturaleza indeterminada.